TC de tórax
Descripción de hallazgos: Vía aérea principal permeable. Pequeñas opacidades nodulares en vidrio esmerilado en la periferia del segmento lateral del lóbulo medio. No se observan focos de condensación ni nódulos sospechosos. Finas bandas atelectásicas bibasales. Superficies pleurales sin alteraciones. Corazón de tamaño normal. Pericardio fino. Grandes vasos mediastínicos de trayecto y calibre normales. No se observan adenopatías mediastínicas ni axilares. Algunos signos de daño hepático. No se identifican lesiones óseas de aspecto agresivo. Secuelas de fractura costales bilaterales sin desplazamiento significativo.
Impresión: Pequeñas opacidades nodulares aisladas en el lóbulo medio, de aspecto inflamatorio - infeccioso. Algunos signos de daño hepático.